Tomografía computada de tórax
Antecedentes: Obs tromboembolismo pulmonar. Obs Insuficiencia cardiaca.
Hallazgos: En el territorio vascular pulmonar no se observan defectos de llene que sugieran trombos. El tronco de la arteria pulmonar de calibre conservado, mide 24 mm. Corazón con tamaño en el límite de la normalidad. La relación VD - VI menor de 1. Aorta torácica trayecto y calibre normal. Linfonodos hiliares y mediastínicos sin alteraciones. Tráquea y bronquios permeables. Leve engrosamiento de paredes bronquiales. Banda atelectásicas basales bilaterales. No se identifican focos de condensación o nódulos sospechosos. Escasos focos de vidrio esmerilado bilateral y algunos hallazgos de tipo inflamatorio de la vía aérea distal en la base del hemitórax derecho y en el lóbulo superior izquierdo. No se observan signos de edema pulmonar. Derrame pleural marginal bilateral. Estructura ósea sin lesiones.
Impresión: Examen sin hallazgos sugerentes de tromboembolismo pulmonar. Algunos cambios inflamatorios de la vía aérea distal y del parénquima pulmonar. Derrame pleural laminar bilateral.